TC de tórax
Hallazgos: Examen con importante artefacto de movimiento respiratorio y adquisición en espiración. Árbol traqueobronquial principal permeable. Engrosamiento septal liso bilateral, asociado a tenues opacidades en vidrio esmerilado perihiliares, mayor que en examen previo. No se observa focos de condensación. Atelectasia parcial de lóbulos inferiores. Engrosamiento pleuroparenquimatoso apical bilateral, mayor a derecha. Moderado derrame pleural bilateral, con densidad de agua, algo mayor a derecha. No se observa neumotórax. Corazón de tamaño normal, con calcificaciones coronarias. No se observa derrame pericárdico. Dilatación del tronco de la arteria pulmonar, mide 33 mm. Ateromatosis cálcica del arco aórtico, vasos supraaórticos y aorta descendente. No se observan linfonodos mayores de 10 mm. Secuelas de fracturas costales bilaterales. Tiroides aumentada de tamaño, con un nódulo calcificaciones a derecha. Ascitis leve. Signos de daño hepático crónico.
Impresión: Moderado derrame pleural bilateral. Algunos signos de edema pulmonar. Ateromatosis aortocoronaria y de vasos supraaórticos. Dilatación del tronco de la arteria pulmonar. Bocio nodular.